Hallazgos:
Arbol tráqueo bronquial principal permeable. Estructuras vasculares mediastínicas sin alteraciones salvo algunas placas calcificadas aisladas en las paredes aórticas. No se observa linfonodos mediastínicos aumentados de tamaño. Bandas atelectásicas en el lóbulo inferior izquierdo. Pequeños focos dispersos de atenuación en vidrio esmerilado en el lóbulo inferior derecho y en el lóbulo medio. No se observa derrame pleural. No se observa derrame pericárdico. Cámaras cardíacas de tamaño normal.

Impresión diagnóstica:
Las imágenes descritas pueden guardar relación con un cuadro infeccioso pulmonar.